Hallazgos:
Examen limitado por artefacto de movimiento respiratorio y adquisición en espiración. Vía aérea principal permeable, con tubo traqueal a 43 mm de la carina. Engrosamiento bilateral de las paredes bronquiales. Moderado enfisema centrolobulillar y paraseptal bilateral, de predominio en los lóbulos superiores. La opacidad nodular antes descrita en segmento anterior de LSD ha disminuido significativamente de tamaño, de 11 a 6 mm. Persisten las opacidades parenquimatosas bibasales asociadas a signos de disminución de volumen, de discreta mayor cuantía que en tomografía previa. No se observa derrame pleural ni neumotórax. Grandes vasos mediastínicos de calibre conservado. Corazón de tamaño normal. Algunos linfonodos mediastínicos menores de 10 mm. Catéter central derecho con extremo distal en vena cava superior. Sonda enteral avanzada abdomen. Esqueleto torácico sin lesiones destructivas.

Impresión:
Leve progresión de las opacidades parenquimatosas bibasales. Enfisema pulmonar moderado. Significativa disminución de tamaño de la opacidad focal del LSD.